INFORME DE TC DE TÓRAX
HALLAZGOS: Tráquea y bronquios permeables y de calibre normal. Nódulo de 9 mm en el segmento anterior del lóbulo superior derecho. Nódulo de 6 mm en el segmento lateral del lóbulo inferior izquierdo. Opacidades lineales que pueden ser de origen residual o atelectásico subsegmentario en el lóbulo medio y la língula. Superficies pleurales normales, sin derrame. No se observan signos de enfermedad pulmonar intersticial. Grandes vasos de configuración normal. Arteria pulmonar aumentada de calibre, el tronco principal mide 3.1 cm. No se observa aumento de tamaño de las cavidades cardíacas derechas. Adenopatía paracardíaca derecha con un diámetro de 1.2 cm. Resto de los ganglios del mediastino se observan de calibre normal. Esófago de calibre normal.
IMPRESIÓN: Nódulos pulmonares de aspecto tomográfico indeterminado. Aumento de calibre del tronco de la arteria pulmonar, que sugiere una hipertensión pulmonar. Adenopatía paracardíaca aislada.